Descripción de hallazgos: Árbol tráqueo-bronquial principal permeable. Grandes vasos mediastínicos de trayecto y calibre normal. Atelectasia subsegmentaria lóbulo medio derecho. Nódulo sólido de 3mm en segmento anterior lóbulo superior izquierdo (imagen 135) y 5mm segmento posterior lóbulo superior derecho (imagen 140). Nódulo 6mm intracisural (imagen 158) probablemente corresponde a linfonodo intracisural. No se observa derrame pleural. No se observa linfonodos mediastínicos aumentados de tamaño. Corazón de tamaño normal. Lesiones focales hepáticas de apariencia quística. Nódulo sólido de la glandula suprarenal izquierda de 12 mm de diámetro.
Impresión: Pequeños nódulos pulmonares de carácter indeterminado. Quistes hepáticos. Nodulo suprarenal izquierdo.